TC DE TÓRAX

HALLAZGOS:
Vía aérea principal permeable. No se observan focos de condensación. Fenómenos atelectásicos en lóbulo medio y lóbulo inferior izquierdo. Algunos nódulos pulmonarse sólidos, el mayor de 5 mm en segmento apicoposterior del lóbulo superior izquierdo, sin variaciones. Nódulos pulmonares bilaterales calcificados, el mayor de 7 mm en segmento posterior del lóbulo superior derecho, sin cambios. No se observa derrame pleural. Grandes vasos mediastínicos de calibre conservado, con placas de ateroma calcificadas parietales aórticas y en troncos supraaórticos. Corazón de tamaño conservado. Calcificaciones en arterias coronarias y plano valvular mitral. Linfonodos mediastínicos de tamaño normal, algunos calcificados.

IMPRESIÓN:
Pequeños nódulos pulmonares de naturaleza indeterminada, estables en tamaño. Nódulos pulmonares bilaterales calcificados sin cambios, posiblemente granulomas. Ateromatosis cálcica aórtica, de troncos supraaórticos y de arterias coronarias.